Tomografía computada de tórax

Hallazgos:
Vía aérea central permeable. Estructuras vasculares mediastínicas de trayecto y calibre normales. Masa mediastínica anterior lateralizada a derecha. Se sitúa anterolateral a la aorta ascendente y aurícula derecha. Mide aproximadamente 56 x 21 mm. Banda atelectásica en el segmento basal anterior del lóbulo inferior derecho. Corazón de tamaño normal. Pericardio fino. Pequeño foco de enostosis en el cuerpo vertebral D8.

Impresión:
Masa mediastínica anterior compatible con timoma Se sugiere complementar estudio con RM para definir relación con aurícula derecha.